Informe de TC de tórax

Hallazgos:
Vía aérea central principal permeable. No identifico foco de condensación. Cambios postquirúrgicos en el segmento lateral del lóbulo inferior izquierdo. Los nódulos pulmonares sólidos bilaterales que se controlan, no han variado significativamente de tamaño. Los de mayor tamaño miden hasta 5 mm y se ubican en ambos lóbulos inferiores y língula (imágenes 219, 240, 245 y 256) Además se identifican numerosos pequeños quistes aéreos, de pared casi imperceptible, que miden hasta 10 mm y de mayor cuantía en ambos lóbulos superiores y en segmentos superiores de los lóbulos inferiores. Respecto a estudio previo no ha variado significativamente en número. Grandes vasos mediastínicos de calibre y trayecto normales. No identifico adenopatías en mediastino. Linfonodo prominente biliar derecho de 10mm, sin cambios significativos. Corazón de tamaño normal. Pericardio fino, sin derrame. Superficies pleurales sin alteraciones. Esqueleto torácico sin lesiones agresivas evidentes. Dilatación esofágica y hernia hiatal por deslizamiento.

Impresión diagnóstica:
Nódulo pulmonares desde controlar establecer número y tamaño. Quistes pulmonares bilaterales, sin cambios significativos. ¿Neumatoceles? ¿enfisema?